TC de tórax

Hallazgos:
Traquea de calibre normal. Tubo traqueal bien situado. Condensación y atelectasia de ambos lóbulos inferiores. Broncograma mucoso en ambos lóbulos inferiores. Condensación en el lóbulo medio, con algunas opacidades nodulares de distribución peri bronquial, con aspecto de cambios inflamatorios a este nivel. En el resto del parénquima pulmonar se ve un aumento de densidad en vidrio esmerilado, que en el lóbulo superior derecho, presenta distribución centro lobulillar. Grandes vasos de configuración y calibre conservado. No se observan colecciones mediastínicas. Corazón de tamaño normal. No se observan linfonodos hiliares o mediastínicos aumentados de tamaño. No se visualizan defectos de llene en el árbol arterial pulmonar. Leve derrame pleural derecho. Fractura de clavícula derecha. Pequeñas fracturas del aspecto anterior de los cuerpos vertebrales de T3 y T4, no relacionados con el canal raquídeo. Vía venosa con extremo en vena cava superior.

Impresión:
Atelectasia de ambos lóbulos inferiores con ocupación del lúmen bronquial por secreciones. Leve derrame pleural derecho. El foco de condensación en el lóbulo medio puede corresponde a un corresponder a compromiso infeccioso. El aumento de densidad en vidrio esmerilado puede estar en un contexto infeccioso o ser secundario a contusión pulmonar. Fractura de clavícula derecha y del aspecto anterior de los cuerpos vertebrales de T3 y T4.